INFORME DE TC DE TÓRAX

HALLAZGOS:
Árbol tráqueo-bronquial principal permeable. Ateromatosis cálcica aórtica en el cayado, aorta descendente y arterias coronarias. Grandes vasos mediastínicos de trayecto y calibre normal. Aorta ascendente mide 28 mm, descendente de 25 mm y tronco pulmonar mide17 mm. Pulmones bien insuflados, sin imágenes de condensación. Atelectasias subsegmentarias bibasales asociados a retículo periférico sugerente de hipoventilación de segmentos basales. Pequeños nódulos de 4 mm y menor 2 mm que impresionan calcificados en segmento superior del lóbulo inferior derecho. No se observa derrame pleural. No se observa linfonodos mediastínicos aumentados de tamaño. Corazón de tamaño normal.

IMPRESIÓN:
Ateromatosis cálcica aórtica y coronaria. Nódulos calcificados de naturaleza benigna.